Tomografía computada de tórax
Descripción de hallazgos: Arbol traqueo bronquial principal permeable. Pulmones bien insuflados. Se observa un patrón retículo intralobulillar y opacidades en vidrio esmerilado de distribución peribroncovascular y subcortical, principalmente en ambos lóbulos inferiores, asociado a bronquiectasias por tracción. Existen áreas de respeto subpleural en el lóbulo inferior izquierdo. No se observa panalización. No se observa derrame pleural. No se observa linfonodos mediastínicos mayores a 10 mm. Grandes vasos mediastínicos sin alteraciones. Múltiples calcificaciones en arterias coronarias y aorta. Corazón de tamaño normal. Derrame pericárdico de moderada cuantía.
Impresión: Los hallazgos descritos son compatibles con enfermedad pulmonar intersticial, con desarrollo de fibrosis. Por la ausencia de panalización y respeto subpleural, se puede plantear la posibilidad de una NSIP variedad fibrosa. La distribución peribroncovascular de algunas alteraciones puede traducir asociación con focos de neumonia organizada. Moderado derrame pericárdico. Enfermedad ateromatosa cálcica aórtica y coronaria.